Informe de TC de tórax

Antecedentes:
Shock séptico sin foco.

Hallazgos:
Tráquea y bronquios: Normales. Parénquima: Leve aumento de densidad y algunas opacidades en vidrio esmerilado peribronquiales y periféricas de predominio en el pulmón derecho. Pleura: Leve derrame izquierdo no tabicado con atelectasia pasiva adyacente. Aorta de calibre y trayecto normal. Aterosclerosis aórtica y coronaria. Arteria pulmonar aumentada de calibre, mide 37 mm.. Aumento de calibre de arterias segmentarias. Vía venosa en vena cava superior. Corazón aumentado de tamaño a expensas de las cavidades izquierdas. Calcificaciones en el anillo mitral. Linfonodos mediastínicos e hiliares normales. Esófago normal. Estructura ósea: Esclerosis difusa en cuerpos vertebrales y esternal. Pared torácica: Sin hallazgos.

Impresión:
Algunas opacidades peribronquiales y periféricas de predominio derecho de aspecto inflamatorio. Leve derrame pleural izquierdo. Cardiomegalia. Signos de hipertensión pulmonar. Aterosclerosis aórtica y coronaria